TC de tórax
Hallazgos: Examen técnicamente adecuado, con buena opacificación de la arteria pulmonar y sus ramas. No se observa defectos de llene en el ramas de las arterias pulmonares compatibles con trombos. Tronco de la arteria pulmonar de 38 mm de diámetro. Corazón aumentado de tamaño, con relación VD/VI <1. Pequeña cantidad de líquido pericárdico. Grandes vasos mediastínicos de trayecto conservado. Ateromatosis aórtica calcificada con placas hipodensas ulceradas en arco aórtico y aorta descendente, sin cambios significativos. Dilatación del arco aórtico, sin cambio significativo. Tráquea y bronquios principales permeables. No se identifica imagen de condensación ni nódulos sospechosos. Engrosamiento septal liso bilateral de predominio apical, sugerente de edema intersticial. Atelectasias subsegmentarias bibasales, en língula y lóbulo medio. Leve derrame pleural bilateral, de predominio izquierdo, con extensión intracisural. No se identifican linfonodos mediastínicos aumentados de tamaño. No se observan lesiones óseas traumáticas ni destructivas. Leve aumento de tamaño de la glándula tiroides.
Impresión: Examen sin evidencia de tromboembolismo pulmonar. Leve derrame pleural bilateral. Atelectasias subsegmentarias bilaterales. Cardiomegalia. Ateromatosis aórtica.